TC de tórax
Descripción de hallazgos: Traquea y vía aérea central permeables. Enfermedad pulmonar difusa, caracterizada por aumento de la densidad del parénquima pulmonar en vidrio esmerilado, de distribución preferente basal, opacidades reticulares, mas abundante en la periferia pulmonar, bronquiectasias y bronquioloectasias por tracción, y ausencia de panalización. La aorta torácica es de calibre normal, la arteria pulmonar tiene un diámetro de 26 mm. Leve hipertrofia de las arterias bronquiales. Dilatación difusa del esófago torácico. No hay derrame pleural ni pericárdico.
Impresión: Enfermedad pulmonar intersticial fibrosa secundaria a colagenopatía Dilatación esofágica en contexto de su enfermedad de base. No hay variaciones significativas al comparar con estudios previos disponibles.